TC de tórax

Descripción de hallazgos:
Se compara con tomografía computada de abdomen del 28 de febrero de este año. Las opacidades focales visibles de las bases pulmonares han desaparecido o remitido parcialmente y han aparecido focos de atenuación en vidrio esmerilado periférico y otros centrolobulillares de distribución peribronquiolar, el mayor de aproximadamente 14 mm de diámetro en la base pulmonar derecha. Traquea y bronquios principales permeables. Vasos mediastínicos de trayecto y calibre normales. Escasas placas calcificadas en las paredes aórticas. Corazón de tamaño normal. Calcificaciones en arterias coronarias. No se observa linfonodos mediastínicos aumentados de tamaño.

Impresión:
Opacidades focales pulmonares migratorias posiblemente de naturaleza inflamatoria. Considerar enfermedad pulmonar eosinofila simple, focos de neumonia organizada.